TC de tórax

Descripción de hallazgos:
Árbol traqueo-bronquial principal permeable. Persiste el nódulo sólido de 5 mm en el lóbulo inferior derecho (imagen 148). No se identifica nuevos nódulos. Superficies pleurales y pericardio sin alteraciones. Corazón de tamaño normal. Grandes vasos mediastínicos de trayecto y calibre normales. No se observa linfonodos mediastínicos mayores de 10 mm. Esqueleto torácico sin lesiones. Catéter de quimioterapia con su extremo distal en vena cava superior.

Impresión:
Nódulo pulmonar del lóbulo inferior derecho, sin cambios respecto a exámenes previos.